TOMOGRAFÍA COMPUTADA DE TÓRAX

HALLAZGOS:
Árbol traqueo-bronquial principal permeable. Pulmones adecuadamente insuflados. Aéreas de opacidad en vidrio esmerilado en el segmento posterior del lóbulo superior derecho, lóbulo medio y principalmente en el lóbulo inferior ipsilateral, de distribución peribroncovascular y periféricas, asociado a áreas de retículo y bronquiectasias en el lóbulo medio e inferior, con algunas áreas de respeto subpleural. Opacidades reticulares en la porción declive del lóbulo inferior izquierdo. No se observa derrame pleural. Corazón de tamaño normal, pericardio sin alteraciones. Ateromatosis de arterias coronarias. Grandes vasos mediastínicos de trayecto y calibre normales. Ateromatosis aórtica. No se observan linfonodos mediastínicos aumentados de tamaño. Esqueleto torácico sin lesiones traumáticas ni infiltrativas evidentes. Cambios degenerativos de la columna dorsal.

IMPRESIÓN:
Los hallazgos descritos en el parénquima pulmonar pueden estar en contexto de un cuadro inflamatorio-infeccioso en evolución. Se sugiere controlar. Ateromatosis aórtica y de arterias coronarias.